Informe de TC de tórax

Hallazgos:
Árbol traqueo-bronquial principal permeable. No se observa focos de condensación ni nódulos sospechosos. Superficies pleurales y pericardio sin alteraciones. Corazón de tamaño normal. Grandes vasos mediastínicos de trayecto y calibre normal. No se observa adenopatías mediastínicas. Esqueleto torácico sin lesiones traumáticas ni destructivas.

Impresión diagnóstica:
Examen sin hallazgos patológicos.